Tomografía computada de tórax

Hallazgos:
Árbol tráqueo bronquial principal permeable. Persiste alteración de la arquitectura pulmonar, con elementos de fibrosis, caracterizados por opacidades de retículo lobulillar e intralobulillar asociado bronquiolectasias y bronquiectasias por tracción de distribución peri broncovascular, de predominio en ambos lóbulos inferiores y lóbulo medio. Además se observan opacidades reticulares subpleurales asociado a vidrio esmerilado. Sin panalización. Disminución de volumen de los segmentos comprometidos, con ascenso de los hemidiafragmas. Se ha resuelto foco en vidrio esmerilado del LSI que era visible en estudio previo. Nódulos pulmonares menores a 4 mm, sin cambios respecto a examen previo. No se observa derrame pleural ni pericárdico. Corazón de tamaño normal. Grandes vasos del mediastino de trayecto y calibre conservado. Calcificaciónes parietales aorticas, coronarias y de vasos supra aórticos. Linfonodos mediastínicos aumentados de tamaño, sin cambios respecto a examen previo. Hemangioma de vértebra torácica T5. Espondilosis dorsal.

Impresión:
Enfermedad pulmonar difusa con elementos de fibrosis, sin cambios significativos respecto a examen previo. Pequeños nódulos pulmonares, sin cambios. Ateromatosis aortica, arterias coronarias y vasos supraorticos.